Informe de TC de tórax
Descripción de hallazgos: Artefactos de movimiento que limita parcialmente la evaluación. Tráquea y bronquios principales permeables, con moderada cantidad de secreciones traqueobronquiales. Derrame pleural bilateral moderado, mayor a derecha. Atelectasias de los segmentos basales posterior y laterales de ambos lóbulos inferiores. Engrosamiento intersticial bilateral, de aspecto congestivo. Pequeño foco de relleno alveolar en segmento apicoposterior del lóbulo superior izquierdo. Corazón aumentado de tamaño, con marcado crecimiento de las cavidades derechas. Algunas calcificaciones en el plano valvular mitral. Tronco de la arteria pulmonar de 27 mm. Placas ateromatosas calcificadas en aorta y en la arteria subclavia izquierda. No se identifican adenopatías mediastínicas ni axilares. Engrosamiento del plano muscular en relación al pectoral menor derecho, con densidad de hasta 54 UH y con algunas áreas hipodensas en su espesor. Adyacente se identifica un linfonodo retropectoral de 7 mm. Osteopenia difusa. Cambios degenerativos de la columna dorsal. Cambios de aspecto edematoso difuso del tejido celular subcutáneo de la pared toracoabdominal. Catéter venoso izquierdo con extremo distal en vena cava superior.
Impresión diagnóstica: Cardiomegalia y signos de congestión pulmonar. Derrame pleural bilateral moderado, con atelectasias segmentarias bibasales. Pequeña foco de relleno alveolar en lóbulo superior izquierdo inespecífico. Engrosamiento del plano muscular en relación al pectoral menor derecho, que dado antecedentes pudiera corresponder a un hematoma. Considerar controlar y eventual estudio dirigido. Ateromatosis aórtica y de vasos supraaórticos